TC de tórax

Hallazgos:
Vía aérea principal permeable. No se identifica focos de condensación ni nódulos pulmonares mayores de 5 mm. No se observa derrame pleural. Corazón de tamaño normal. Pericardio sin alteraciones. Grandes vasos mediastínicos de calibre normal. No se observan linfonodos mediastínicos aumentados de tamaño. Esqueleto torácico sin lesiones infiltrativas. Cambios degenerativos multisegmentarios de la columna dorsal, con calcificación parcial del ligamento longitudinal anterior. Colección hidroaérea del aspecto anterolateral izquierdo del espacio visceral cervical asociada a engrosamiento del esófago cervical, cambios inflamatorios de las partes blandas adyacentes y adenopatías cervicales bajas ipsilaterales de aspecto reactivo. Estos hallazgos han sido descritos en TC de cuello con contraste reciente. Clips quirúrgicos en lecho vesicular.

Impresión diagnóstica:
Tomografía computada de tórax sin hallazgos de significado patológico.